Descripción de hallazgos:
Tráquea y bronquios permeables. En el parénquima pulmonar no se observan nódulos, signos de compromiso intersticial ni focos de condensación. Superficies pleurales normales. Grandes vasos de configuración y calibre conservado. Corazón de tamaño normal. La adenopatía de la ventana aorto pulmonar ha disminuido de tamaño, actualmente mide 1.2 cm. Catéter venoso con extremo en vena cava.